Hallazgos:
Vía aérea central principal permeable. No se identifican focos de condensación ni áreas de opacidad en vidrio esmerilado. No se observan nódulos pulmonares de aspecto sospechoso. Pequeño nódulo calcificado apical derecho de 3 mm, benigno. Superficies pleurales y pericardio sin alteraciones. Grandes vasos mediastínicos de calibre y trayecto habitual. Corazón de tamaño normal. Linfonodos mediastínicos menores de 10 mm. Tejido tímico en mediastino visceral, de aspecto habitual. Esqueleto torácico sin lesiones agresivas evidentes. Algunos divertículos en segmentos visibles del colon descendente.

Impresión:
Estudio torácico sin hallazgos patológicos. Diverticulosis colónica.